Informe de TC de tórax
Hallazgos: En el territorio vascular pulmonar no se observan defectos de llene que sugieran tromboembolismo. El tronco de la arteria pulmonar principal mide 26 mm. Corazón de tamaño normal. La relación ventrículo derecho- ventrículo izquierdo es menor de 1. El pericardio sin alteraciones. Linfonodos hiliares y mediastínicos normales. Aorta torácica de calibre y trayecto conservado. Traquea y bronquios permeables. Opacidades hipoventilatorios basales posteriores bilaterales. No se observa derrame pleural. Leve cantidad de líquido libre perihepático y periesplénico.
Impresión: Examen negativo para tromboembolismo pulmonar. Leve cantidad de líquido libre intra abdominal visible en estos cortes.